TC de tórax
Descripción de hallazgos: Examen técnicamente adecuado, con buena opacificación de la arteria pulmonar y sus ramas. No se observan defectos de llene en el árbol arterial pulmonar compatibles con trombos. Tronco de la arteria pulmonar de 22 mm de diámetro. Cámaras cardiacas de tamaño conservado, con relación VD/VI < 1. Grandes vasos mediastínicos de calibre normal permeable. Como variante la arteria carótida común izquierda se origina del tronco arterioso braquiocefálico. No se observan linfonodos mediastínicos aumentados de tamaño. Superficies pleurales y pericardio sin alteraciones. Árbol traqueo-bronquial principal permeable. Algunas secreciones traqueales. Pulmones adecuadamente insuflados, sin imágenes de condensación ni nódulos mayores de 5 mm. Esqueleto torácico sin lesiones de aspecto destructivo ni infiltrativo evidentes. Reservorio quimioterapia en región pectoral derecha, con extremo distal del catéter en vena cava superior.
Impresión: Examen sin evidencias de tromboembolismo pulmonar.